Tomografía computada de tórax
Hallazgos: Válvula aórtica bicúspide tipo 1, con rafe entre velos coronarios. No presenta calcificaciones y su apertura sistólica es amplia. La raíz aórtica presenta diámetro de 27 mm a nivel de los senos. La aorta ascendente mide 25 mm. Arco aórtico a izquierda, con secuencia de origen convencional de los troncos. Mide 16 mm en segmento transverso. Elongación del tramo entre la carótida y la subclavia izquierdas. Endoprótesis bien expandida en la unión del arco con la aorta descendente, con un diámetro efectivo de 10 mm. El diámetro de la aorta descendente distal a endoprótesis alcanza 16 mm, y a nivel del diafragma 15 mm. No hay colaterales aórticas. Tronco pulmonar de calibre normal, mide 19 mm de diámetro. Corazón de tamaño normal. Pericardio fino. Tráquea y bronquios principales permeables. Tenue engrosamiento bronquial difuso. No se observan focos de condensación ni nódulos pulmonares sospechosos. Superficies pleurales sin alteraciones. No se observan linfonodos mayores de 10 mm. Esqueleto tóracico sin lesiones traumáticas ni destructivas.
Impresión diagnóstica: Coartación aórtica tratada con endoprótesis, con leve estenosis residual. Válvula aórtica bicúspide.